Informe de TC de tórax

Descripción de hallazgos:
Arbol tráqueo bronquial principal permeable. Grandes vasos mediastínicos de calibre y trayecto normal. Tubo pleural ingresando por sexto espacio intercostal, con leve neumotórax derecho. A nivel de la cisura mayor se observa una cavidad aérea de 17 mm, de pared gruesa, con una estructura bronquiolar cercana a la interfase (mide 1 mm.), pero sin demostrar comunicación al árbol bronquial. Opacidad retráctil con suturas en lóbulo superior derecho. Atelectasias bibasales. No se observan focos de condensación vistos en tomografía previa del 05.07.2012. No se observa linfonodos mediastínicos aumentados de tamaño. No se observa derrame pleural ni neumotórax a izquierda. Corazón de tamaño normal. No se observa derrame pericárdico. Leve enfisema subcutáneo a derecha.

Impresión diagnóstica:
Leve neumotórax derecho en tratamiento asociado a fina estuctura bronquiolar periférica, que puede reflejar una pequeña fístula.